TC DE TÓRAX
HALLAZGOS: Árbol traqueobronquial principal permeable. Opacidades en vidrio esmerilado que comprometen extensamente todos los lóbulos pulmonares asociado a engrosamiento intersticial, configurando patrón en empedrado. Hacia el aspecto posterior de ambos lóbulos inferiores se observan además focos de condensación. Enfisema paraseptal leve y trazas de centroacinar, de predominio en lóbulos superiores. No se observan nódulos pulmonares sospechosos. Superficies pleurales y pericardio sin alteraciones. Derrame pleural laminar izquierdo. Corazón de tamaño normal. Calcificaciones coronarias. Grandes vasos mediastínicos de trayecto y calibre normales. Calcificaciones aórticas. Tronco de la arteria pulmonar de 27mm. Esqueleto torácico sin lesiones agresivas. Cambios degenerativos en columna. En segmentos visibles del abdomen se aprecian dos cálculos calcificados de 1 y 3 mm en riñón izquierdo y en riñón derecho una lesión cortical con densidad líquida de 25 mm y con su pared parcialmente calcificada.
IMPRESIÓN: Hallazgos altamente sospechosos de neumonía COVID-19. Enfisema pulmonar. Derrame pleural laminar izquierdo. Ateromatosis aortocoronaria. Nefrolitiasis izquierda y lesión renal derecha no caracterizable completamente, posiblemente quística.